INFORME DE TC DE TÓRAX
HALLAZGOS: En el territorio vascular pulmonar no se observan defectos de llene que sugieran tromboembolismo. El tronco en la arteria pulmonar mide 31 mm. La relación ventrículo derecho-ventrículo izquierdo es menor de 1. No se observan trombos intracavitarios. Aorta torácica de calibre conservado, con cambios ateromatosos. Leve derrame pleural bilateral, mayor a derecha. Atelectasia basal derecha adyacente al derrame . Atelectasia completa del lóbulo superior izquierdo asociado a bronquiectasias quísticas y varicosas en su espesor. Importante disminución de volumen del lóbulo inferior izquierdo, con disminución de la vascularización. Algunas bronquiectasias aisladas también en este lóbulo. Granulomas calcificados izquierdos. En la pared torácica destaca una plastía en la región superior que se asocia a la atelectasia pulmonar izquierda descrita. Desviación del mediastino al lado izquierdo con compresión del tronco braquio cefálico, lo que determina circulación colateral por la pared y a través de la vena ácigos.
IMPRESIÓN: Examen sin hallazgos sugerentes de tromboembolismo pulmonar. Leve derrame pleural derecho y atelectasia adyacente. Importante atelectasia pulmonar izquierda mayor en el lóbulo superior asociado a bronquiectasias, con mayor probabilidad secundario a secuelas de tuberculosis. Plastía de pared torácica.